Informe de TC de tórax

Hallazgos:
Respecto a examen previo persiste derrame pleural bilateral, de similar cuantía (moderada). Persiste condensación asociada a disminución de volumen, del lóbulo inferior izquierdo, sin cavitación ni signos de necrosis. Persisten también pequeñas opacidades pulmonares probablemente heterogéneas infecciosas distribuidas en ambos campos. No observo neumotórax. No observo adenopatías mediastínicas. Aorta y arteria pulmonar de calibre normal. Corazón de tamaño normal, no hay derrame ni otras alteraciones pericárdicas. Esófago torácico con sonda enteral en su interior, la cual se encuentra dirigida hacia el abdomen. El árbol tráqueo bronquial principal permeable. Tubo traqueal bien posicionado. Imagen de trombo que ocupa parcialmente el lumen de la vena yugular interna izquierda. Fracturas costales consolidades bilaterales y esternal también consolidadas.

Impresión:
Derrame pleural bilateral, estable. Pequeñas opacidades pulmonares bilaterales de distribución peribronquial y probable etiología infecciosa. Condensación atelectásica del lóbulo inferior izquierdo, sin variación. Trombosis yugular interna izquierda parcial.